TC de tórax

Hallazgos:
Árbol traqueo-bronquial principal permeable. Leve engrosamiento de las paredes bronquiales. Parénquima pulmonar sin imágenes de condensación. Pequeño nódulo de 4 mm en el segmento superior del lóbulo inferior izquierdo (imagen 96), sin cambios desde junio del 2015. No han aparecido nuevos nódulos. Persisten sin cambios significativos las tenues densidades micronodulares centrolobulillares de los lóbulos superiores. Corazón de tamaño normal. No se observa derrame pericárdico. Grandes vasos mediastínicos de trayecto y calibre normales. Placas de ateroma parietales aórticas. Origen desde el cayado aórtico de la arteria vertebral izquierda, como variante anatómica. Linfonodos paratraqueales bilaterales de hasta 9 mm, sin cambios. No se observa derrame pleural. Esqueleto torácico sin lesiones óseas destructivas. Nódulo tiroideo izquierdo hipodenso de similar tamaño que en estudio previo.

Impresión:
Nódulo pulmonar izquierdo de naturaleza indeterminada, sin variación significativa en tamaño desde junio del 2015. Resto sin cambios.